Informe de TC de tórax

Hallazgos:
Árbol tráqueo-bronquial principal permeable. Pequeño traqueocele posterolateral derecho. Grandes vasos mediastínicos de trayecto y calibre normal. Pulmones bien insuflados, sin imágenes de condensación. Fina banda atelectásica en el segmento medial del lóbulo medio. Nódulo sólido de 3 mm en el segmento basal posterior del lóbulo inferior derecho. Nódulo de 2 mm en el segmento basal lateral del lóbulo inferior izquierdo. No se observa derrame pleural. No se observa linfonodos mediastínicos aumentados de tamaño. Corazón de tamaño normal.

Impresión:
Pequeños nódulos pulmonares de naturaleza indeterminada.